Tomografía computada de tórax

Descripción de hallazgos:
Tráquea y bronquios permeables, de calibre normal. Banda atelectásica en el lóbulo superior derecho. Pequeño foco de condensación en el segmento lingular inferior asociado a leve dilatación bronquial y bandas atelectásicas a este nivel. No se observa derrame pleural. Grandes vasos de trayecto normal. El tronco de la arteria pulmonar mide 31 mm. Corazón de tamaño normal. Leve cantidad de líquido pericárdico. Linfonodos hiliares y mediastínicos normales. Vía venosa con extremo con aurícula.

Impresión diagnóstica:
Banda atelectásica derecha. Pequeña condensación en la língula. Derrame pericárdico leve.